TC de tórax
Descripción de hallazgos: Árbol traqueo-bronquial principal permeable. Pulmones adecuadamente insuflados, sin imágenes de condensación ni nódulos. Superficies pleurales y pericardio sin alteraciones. No se observa derrame pleural ni neumotórax. Corazón de tamaño normal. Grandes vasos mediastínicos de trayecto y calibre normales. No se observan linfonodos mediastínicos aumentados de tamaño. Parrilla costal sin lesiones óseas traumáticas ni destructivas evidentes. Defecto óseo compatible con fractura de la apófisis transversa derecha de L1.
Impresión: Defecto óseo compatible con fractura de la apófisis transversa derecha de L1. Correlacionar clínicamente.